INFORME DE TC DE TÓRAX

ANTECEDENTES:
Carcinoide intestinal con metástasis hepáticas. Se compara con tomografía del 16 de enero de 2019.

DESCRIPCIÓN DE HALLAZGOS:
Vía aérea permeable. Parénquima sin focos de condensación ni nódulos sospechosos. Pleura normal. Aorta de trayecto y calibre conservado. Arteria pulmonar de calibre normal. Corazón aumentado de tamaño a expensas de las cavidades derechas. Leve derrame pericárdico. Linfonodos hiliares y mediastínicos de tamaño normal. Esófago de grosor conservado. Estructura ósea sin lesiones.

IMPRESIÓN DIAGNÓSTICA:
Examen sin evidencias de diseminación torácica. Cardiomegalia.